Hallazgos:
Vía aérea principal permeable. La formación nodular del lóbulo medio se ha resuelto, persiste una gruesa banda adyacente a la superficie pleural que estaba presente también en estudios anteriores. Cambios quirúrgicos en el lóbulo inferior derecho no presentan cambios. Adyacente al bronquio del segmento superior se observa un nódulo de similar tamaño, medía 9 mm y actualmente 8 mm. Múltiples pequeños nódulos pulmonares bilaterales, la mayoría con atenuación en vidrio esmerilado, estables en número y tamaño, respecto a estudio previo. Persisten los cambios cicatriciales en el pulmón derecho, sin cambios significativos. No se observa derrame pleural. Grandes vasos mediastínicos permeables, de calibre y trayecto conservado. Calcificaciones parietales aórticas. Corazón con aumento de tamaño de las cámaras izquierdas. Leve cantidad de líquido pericárdico, similar a estudio previo. No se observa adenopatías mediastínicas o hiliares. Pequeña hernia hiatal por deslizamiento. Reservorio en hemitórax izquierdo, con extremo distal de catéter en vena innominada. Esqueleto torácico sin lesiones de tipo infiltrativo. Secuelas de fracturas costales derechas.

Impresión:
Resolución del nódulo del lóbulo medio. Pequeños nódulos pulmonares bilaterales sin cambios. Resto del estudio sin variaciones.